Tomografía computada de tórax

Hallazgos:
Adecuado contraste de arteria pulmonar y ramas principales. Las imágenes de trombo en arterias del lobulo medio y lobulo inferior derecho han desaparecido, perisistiendo solo pequeño defecto de llene central en la rama arterial para el segmento basal posterior del lóbulo inferior derecho. Arteria pulmonar de calibre normal, mide 22 mm a nivel del tronco. Corazón de tamaño conservado, con una relación ventrículo derecho/ventrículo izquierdo menor de uno. Aorta permeable y de calibre normal. No se observan linfonodos mediastínicos mayores de 10 mm. Pulmones sin focos de condensación. Atelectasias subsegmentarias basales derechas. Nódulos pulmonares de 4 mm en el segmento superior y en el segmento basal lateral del lóbulo inferior izquierdo, sin cambios con respecto a tomografía computada previa. No se observa derrame pleural ni neumotórax.

Impresión:
Trombo residual en rama subsegmentaria del lóbulo inferior derecho sin signos de sobrecarga ventricular derecha. Nódulos pulmonares izquierdos de naturaleza indeterminada, estables en tamaño.